HALLAZGOS: Examen técnicamente adecuado, con buena opacificación de la arteria pulmonar y sus ramas. No se observan defectos de llene en el árbol arterial pulmonar compatibles con trombos. Tronco de la arteria pulmonar de 32 mm de diámetro. Cardiomegalia, con relación VD/VI < 1. Ateromatosis coronaria. Grandes vasos mediastínicos de calibre normal. Origen común del tronco arterial braquiocefálico y de la arteria carótida interna izquierda como variante de la normalidad. Placas ateromatosas calcificadas del arco, aorta ascendente, vasos supraaórticos y aorta descendente. No se observan linfonodos mediastínicos mayores a 10 mm. Leve derrame pleural bilateral y cisural derecho, con atelectasias pasivas de los segmentos posteriores de los lóbulos inferiores. Pericardio sin alteraciones. Árbol traqueo-bronquial principal permeable. Opacidades en vidrio esmerilado, con engrosamiento septal liso, y condensaciones de predominio peribroncovascular, que comprometen todo lóbulos pulmonares. Espondilosis dorsal. Esqueleto torácico sin lesiones traumáticas ni de aspecto agresivo. Bocio. Colelitiasis. Adenoma suprarrenal izquierdo de 10 mm.
IMPRESIÓN DIAGNÓSTICA: Examen sin evidencias de tromboembolismo pulmonar. Hallazgos sugerentes de neumonía por COVID-19. El diagnóstico diferencial es con otras neumonías virales. Cardiomegalia. Ateromatosis aortocoronaria y de vasos supraaórticos. Leve dilatación del tronco arteria pulmonar. Leve derrame pleural bilateral y cisural derecho, con atelectasia pasiva de los segmentos posteriores de los lóbulos inferiores. Bocio. Colecistolitiasis. Adenoma suprarrenal izquierdo.